TC de tórax

Hallazgos:
El árbol traqueobronquial principal se observa permeable. Pequeño traqueocele en la pared posterolateral derecha de la tráquea proximal. Las estructuras vasculares mediastínicas no presentan alteraciones. Signos de enfisema pulmonar de grado leve. En el segmento apico posterior del lóbulo superior izquierdo se observa una imagen densa, aplanada, de aproximadamente 15 mm de diámetro en el eje mayor, de contornos espiculados. En este lóbulo se observa al menos otras tres imágenes nodulares pequeñas no mayores de 3 mm de diámetro y un nódulo completamente calcificado de 4 mm de diámetro a nivel de la língula. Otro nódulo completamente calcificado de similar tamaño se observa en el segmento basal anteriomedial del lóbulo inferior izquierdo. Bronquiectasias cilíndricas y varicosas en el segmento superior del lóbulo inferior derecho y segmentos basales de este lóbulo. También se observa algunas bronquiectasias cilíndricas en el lóbulo superior izquierdo. En los lóbulos donde existen bronquiectasias se observa también áreas de mayor transparencia, con vasos de menor calibre, que posiblemente representan zonas de atrapamiento aéreo por bronquiolitis constrictiva secundaria. Pequeños nódulos calcificados en el lóbulo inferior derecho.

Impresión:
Bronquiectasias en los lóbulos mencionados asociados a fenómenos de bronquiolitis constrictiva. Nódulos calcificados de aspecto benigno. Lesión plana en el segmento apicoposterior del lóbulo superior izquierdo. Si bien las lesiones planas generalmente corresponden a lesiones de tipo cicatricial, en este caso en particular los contornos espiculados hacen necesario considerar la posibilidad de lesión neoplásica.